Tomografía computada de tórax
Hallazgos: Persiste la dilatación y el complejo hematoma-disección de la aorta descendente, que se extiende desde el origen de la arteria subclavia derecha hasta la aorta abdominal. Ha disminuido la extensión y el grosor del hematoma, y también la extensión del lumen falso. En la región superior persiste una laguna vascular en el espesor de la pared que mide 26 x 17 x 10 mm. A este nivel la aorta presenta su diámetro máximo (39 mm), levemente menor que en el estudio previo y con morfología de un aneurisma sacular. Corazón levemente aumentado de tamaño a expensas de la aurícula izquierda. Persisten las calcificaciones de los planos valvulares y de las coronarias descritos en estudio previos. Adecuada opacificación del tronco pulmonar y de sus ramas, sin observarse defectos de llenado. Tronco de la arteria pulmonar de 27 mm. Tráquea y bronquios principales permeables. No se han agregado focos de condensación. Finas bandas atelectásicas subsegmentarias bilaterales sin cambios. Resolución del derrame pleural bilateral. Se ha retirado el catéter venoso central de inserción periférica derecho. Secuelas de fracturas costales y esternal sin cambios. Acuñamiento anterior de T7 sin cambios.
Impresión: Complejo hematoma-disección de la aorta descendente Stanford B que presenta disminución de la extensión del hematoma intramural y la disección. Discreto menor diámetro máximo que en el estudio anterior. Dilatación sacular superior de la aorta descendente. Resolución del derrame pleural bilateral. Resto del estudio sin cambios significativos.